Hallazgos:
Se logra adecuado contraste a nivel de arteria pulmonar y ramas segmentarias. No se observan defectos de llene sugerentes de trombos. Leve dilatación del tronco de la arteria pulmonar, mide 31 mm a nivel de la bifurcación. Cámaras cardiacas de tamaño normal, sin desviación de septo y con relación VD/VI menor a 1. Grandes vasos mediastínicos de trayecto y calibre normal. Como variante anatómica se identifica un origen común de las arterias innominada y carótida izquierdo. Leve ateromatosis aórtica. Árbol tráqueo-bronquial principal permeable. Focos de condensación y opacidades parcheadas en vidrio esmerilado, bilaterales, de predominio periférico y en los lóbulos inferiores, asociadas a leve engrosamiento reticular. No se identifican nódulos pulmonares sospechosos. Superficies pleurales y pericardio sin alteraciones. No se observa derrame pleural. No se observa linfonodos mediastínicos aumentados de tamaño. Pequeña hernia hiatal por deslizamiento.

Impresión:
Examen sin evidencias de tromboembolismo pulmonar. Compromiso parenquimatoso pulmonar multifocal bilateral sugerente de neumopatía COVID-19. Pequeña hernia hiatal. Leve ateromatosis aórtica.